Informe de TC de tórax

Descripción de hallazgos:
Árbol traqueo-bronquial principal permeable, con secreciones traqueales. No se observa imágenes de condensación ni nódulos sospechosos. Leve derrame pleural derecho, de significativa menor cuantía que en estudio previo. Pericardio sin alteraciones. Corazón de tamaño normal. Grandes vasos mediastínicos de trayecto y calibre conservado. Ateromatosis calcificada aortocoronaria. No se identifica linfonodos mediastínicos aumentado de tamaño. Linfonodo paracardíaco derecho sin cambios. No se observa lesiones óseas infiltrativas ni destructivas. Signos de fracturas antiguas de 2º, 3º y 4º costillas izquierdas. Nódulo tiroideo izquierdo hipodenso de 9 mm. Calcificaciones en glándula mamaria izquierda sin cambios.

Impresión:
Control de colangiocarcinoma operado sin signos de diseminación torácica. Leve derrame pleural derecho, de menor cuantía. Ateromatosis calcificada aortocoronaria. Nódulo tiroideo izquierdo.